Hallazgos: Neumonía multilobar, covid negativo. Hallazgos. Vía aérea principal permeable. Abundantes secreciones en el lumen de la tráquea proximal. Moderado derrame pleural izquierdo, no loculado, con densidad de agua. Leve derrame pleural derecho. Vidrio esmerilado y engrosamiento septal constituyendo un patrón en "empedrado" que comprometen gran parte del pulmón izquierdo, asociado algunas áreas confluentes de condensación. Otros focos similares en el lóbulo inferior derecho y más pequeños en el lóbulo superior derecho. Axial del lóbulo inferior izquierdo. Grandes vasos mediastínicos de calibre conservado. Calcificaciones parietales aórticas. Extensas calcificaciones en los velos de la válvula aórtica. Corazón de tamaño normal. Leve derrame pericárdico. Calcificaciones en el anillo mitral y las arterias coronarias. No se observaron linfonodos mayores de 10 mm. Sin lesiones óseas de carácter agresivo.
Impresión: Derrame pleural izquierdo moderado y derecho leve. Vidrio esmerilado y focos de relleno alveolar bilaterales compatibles con neumonía multifocal. Ateromatosis aortocoronaria. Leve derrame pericárdico.